Informe de TC de tórax
Descripción de hallazgos: Se obtiene contraste adecuado de la arteria pulmonar y sus ramas. Tronco de la arteria pulmonar de calibre normal. En rama segmentaria basal posterior del lobulo inferior derecho y basal lateral del lobulo inferior izquierdo se observa pequeños defectos de llene centrales, compatibles con trombos Cámaras cardíacas de tamaño normal. Relación VD/VI menor a 1. En relación a tomografía computada previa se observa discreto aumento del compromiso septal y de las áreas de atenuación en vidrio esmerilado en ambos pulmones. El compromiso mediastínico no presenta cambios significativos. Árbol tráqueo-bronquial principal permeable. Derrame pleural laminar a derecha.
Impresión: Imagenes compatibles con tromboembolismo pulmonar segmentario, sin evidencias de sobrecarga ventricular derecha. Compromiso pulmonar y mediastinico por su enfermedad de base.